TC de tórax
Hallazgos: Se observa nódulos pulmonares calcificados de aspecto benigno en ambos pulmones. Nódulo periférico de 5 mm. de diámetro en el segmento posterior del lóbulo superior derecho. Nódulo en vidrio esmerilado de 5 mm. de diámetro en el segmento posterior del lóbulo superior derecho. Nódulo periférico de 5 mm. de diámetro en el segmento apical del lóbulo superior derecho. El árbol tráqueo bronquial principal se observa permeable. Las estructuras vasculares mediastínicas no presentan alteración. No se observa linfonodos mediastínicos aumentados de tamaño. Cámaras cardíacas de tamaño normal.
Impresión: Pequeños nódulos pulmonares sólidos de naturaleza indeterminada. Nódulos pulmonares calcificados de aspecto benigno .